TC de tórax

Hallazgos:
Tubo traqueal bien posicionado. Bronquios principales permeables. Pulmones adecuadamente insuflados, presenta alteración difusa de la arquitectura caracterizado por opacidad reticular tanto peribroncovascular como periférica, algunos focos lobulillares de consolidación de predominio en lóbulo inferior derecho, asociado a zonas hiper reducidas compatible con atrapamiento aéreo, y bronquiectasias por tracción, sin panal. No observo alteraciones de la pleura, ni en pericardio. Hernia hiatal por deslizamiento, contiene fundus gástrico. Corazón aumentado de tamaño, con metaplasia adiposa antero septal. Aorta torácica aumentada de calibre a 40 mm en segmento ascendente, segmento descendente marcadamente tortuoso. Tronco de arteria pulmonar de calibre normal. No observo linfonodos mediastínicos mayores de 10 mm.

Impresión diagnóstica:
Enfermedad pulmonar difusa con elementos de fibrosis y patrón no consistente con UIP, sugerente de neumonía intersticial por hipersensibilidad. Pequeños focos de consolidación de predominio en lóbulo inferior derecho que pueden presentar sobreinfección o componente de neumonía organizada. Secuelas de infarto miocardico en territorio de la DA. Hernia hiatal. Leve ectasia de aorta ascendente.